Antecedentes clínicos:
Estenosis aórtica severa, cardiopatía coronaria, operada en 1998. No se cuenta con exámenes previos.

Hallazgos:
Vía aérea principal permeable, con engrosamiento difuso de las paredes bronquiales. No se observa focos de condensación. Bandas atelectásicas bibasales. Enfisema pulmonar paraseptal sustancial y leve enfisema paraseptal. Opacidad pulmonar focal en vidrio esmerilado de aproximadamente 21 mm en el segmento apical del lóbulo superior derecho (imagen 116). Nódulo sólido ovalado de 6 mm en el segmento medial del lóbulo medio, paracisural, posiblemente linfonodo intrapulmonar. No se observa derrame pleural. Grandes vasos mediastínicos permeables y de calibre conservado, con extensas placas de ateroma parcialmente calcificadas aórticas en todos sus segmentos y en troncos supraaórticos, de superficie ulcerada aorta descendente y en el arco distal. No se observa hematoma intramural ni cambios inflamatorios perivasculares. Dudoso flap antiguo de disección en la aorta descendente infrarrenal, parcialmente evaluable. Orígenes de los troncos supraaórticos, tronco celíaco, arteria mesentérica superior y arterias renales permeables, todos con placas de ateroma parcialmente calcificadas, especialmente en arteria subclavia izquierda proximal y en arteria mesentérica superior, en esta última determinan estenosis mayor del 50%. Corazón de tamaño conservado, con aumento de grosor de las paredes del VI hasta 15 mm. Calcificación del anillo mitral y arterias coronarias y extensas calcificaciones en el plano valvular aórtico. El índice de calcio de la válvula aórtica es de 2743 UA. No se observa adenopatías. Pequeña hernia hiatal por deslizamiento. Alambres de esternotomía continuos y clips de revascularización miocárdica. No se observa lesiones óseas de carácter destructivo.

Impresión:
Opacidad pulmonar focal del lóbulo superior derecho, de naturaleza indeterminada. Signos de valvulopatía aórtica. Enfisema pulmonar. Ateromatosis aortocoronaria y de troncos supraaórticos, según lo descrito. Hipertrofia ventricular izquierda.